Informe de TC de tórax
Hallazgos: Tráquea y bronquios principales permeables y de calibre normal. En el segmento anterior del lóbulo superior izquierdo se observa un pequeño nódulo de 2-3 mm. No se observan focos de condensación. Superficies pleurales normales. Grandes vasos de configuración y calibre conservado. Corazón de tamaño normal. No se observan linfonodos hiliares o mediastínicos aumentados de tamaño. Glándulas suprarrenales normales. Quistes renales izquierdos.
Impresión: Tomografía computada de tórax sin hallazgos significativos.